Informe de TC de tórax
Hallazgos: Tráquea y bronquios principales permeables. Parénquima pulmonar bien expandido. Atelectasia pasiva en relación a derrame pleural derecho. No observo foco de consolidación pulmonar. La aorta y el corazón son de calibre y trayecto normal, moderada elongación y ateromatosis de la aorta . No hay derrame pericárdico. Derrame pleural derecho, con un espesor de 2 cm., y realce lineal difuso de la pleura, en un patrón que sugiere empiema, además hay pequeñas burbujas de gas en el espesor del derrame descrito, con respecto al estudio previo la cuantía de dicho derrame no se ha modificado en forma significativa. Persiste el aumento de volumen en torno a la articulación esterno clavicular izquierda, y de plano de la fascia adyacente, con aspecto de un proceso inflamatorio infeccioso. Elementos de fijación en la columna dorsal baja. Vía venosa central yugular derecha con extremo distal a nivel de la vena cava superior.
Impresión: Derrame pleural derecho, con realce sugerente de empiema. Proceso inflamatorio de articulación esterno clavicular izquierda, que plantea posible artritis séptica.